Tomografía computada de tórax
Descripción de hallazgos: Vía aérea principal permeable. No se observan focos de condensación ni nódulos pulmonares de carácter sospechoso. Sin evidencia de derrame pleural. Reservorio de quimioterapia con catéter con su extremo distal en unión cavo atrial. Grandes vasos mediastínicos permeables y de calibre normal. Corazón de tamaño normal, no se observa derrame pericárdico. Adenopatía paracardíaca derecha de menor tamaño que en estudio previo, actualmente mide 5 mm. Adenopatía paratraqueal inferior derecha sin cambios significativos. Linfonodos en relación a la cadena mamaria interna derecha no presentan variaciones. No han aparecido lesiones óseas de aspecto agresivo. Material de osteosíntesis en el extremo proximal humeral derecho. Hemangioma en el cuerpo vertebral de T8 sin cambios.
Impresión: Disminución de tamaño de adenopatía paracardíaca derecha y estabilidad de la adenopatía paratraqueal inferior derecha. Linfonodos en relación a la cadena mamaria interna sin variación. Resto del estudio sin cambios significativos.